Tomografía computada de tórax

Hallazgos:
Árbol traqueo-bronquial principal permeable. Engrosamiento difuso de las paredes bronquiales con algunas áreas de impactación mucosa, asociado a pequeñas opacidades nodulares centrolobulillares en ambos campos pulmonares. No se observan imágenes de condensación. Nódulo de 8 mm en segmento apicoposterior de lóbulo superior izquierdo (imagen 91), sin cambios respecto a estudio previo. Superficies pleurales en pericardio sin alteraciones. Corazón de tamaño normal. Calcificación de arterias coronarias. Grandes vasos mediastínicos de trayecto y calibre normales. Ateromatosis cálcica de aorta ascendente arco aórtico y aorta descendente y de vasos supraaórticos. No se observa linfonodos mediastínicos aumentados de tamaño. Linfonodos mediastínicos calcificados. Esqueleto torácico sin lesiones traumáticas ni destructivas. Nódulo calcificado tiroideo izquierdo de 6 mm.

Impresión:
Cambios inflamatorios de la vía aérea. Nódulos pulmonares izquierdos, estables respecto a estudio previo. Ateromatosis cálcica aorto-coronaria y de vasos supraaórticos.